Descripción de hallazgos:
Ocupando gran parte del hemitórax derecho y mediastino anterior se observa una masa sólida de 19 x 19 x 21 cm, con calcificaciones, áreas de aspecto quístico y otras con densidad de tejido adiposo. Provoca importante desplazamiento de estructuras mediastínicas, con perdida de los planos de clivaje con pericardio y pared lateral de la traquea. Hacia anterior y lateral contacta ampliamente con la superficie pleural. Provoca atelectasia compresiva del parénquima pulmonar adyacente y eversión de la cúpula frénica derecha con compresión del parénquima hepático. Derrame pleural derecho laminar. Derrame pericardico de moderada cuantía. Adenopatías mediastínicas prevasculares, de 1.8 cm y 2.9 cm. Pulmón izquierdo sin alteraciones, salvo una opacidad focal de 9 mm en segmento basal lateral de lóbulo inferior.

Impresión diagnóstica:
Gran masa del hemitórax derecho, de origen probablemente mediastínico , cuyas características (tejido adiposo, calcificaciones y probable invasión de estructuras adyacentes) hacen plantear la posibilidad de un Teratocarcinoma.